TC de tórax

Hallazgos:
Árbol traqueo-bronquial principal permeable. No se observa imágenes de condensación. Dos nódulos sólidos calcificados, de 2 mm en el segmento apical del lóbulo superior derecho (imagen 30) y de 4 mm en el segmento medial del lóbulo medio (imagen 169), benignos. No se observa nódulos sospechosos. Superficies pleurales y pericardio sin alteraciones. Corazón de tamaño normal. Grandes vasos mediastínicos de calibre y trayecto normales. No se observa linfonodos mediastínicos mayores de 10 mm. Esqueleto torácico sin lesiones traumáticas ni infiltrativas.

Impresión diagnóstica:
Examen sin hallazgos de significado patológico.